Hallazgos:
Examen técnicamente adecuado, con buena opacificación de la arteria pulmonar y sus ramas. No se observan defectos de llene en el árbol arterial pulmonar compatibles con trombos. Tronco de la arteria pulmonar de 22 mm de diámetro. Cámaras cardiacas de tamaño conservado, con relación VD/VI < 1. Grandes vasos mediastínicos sin alteraciones. No se observan linfonodos mediastínicos aumentados de tamaño. Superficies pleurales y pericardio sin alteraciones. Árbol traqueo-bronquial principal permeable. Signos de hipoinsuflación de ambas bases pulmonares. Algunas pequeñas opacidades en vidrio esmerilado basales posteriores bilaterales. No observo condensaciones. Atelectasias subsegmentarias bibasales No identifico nódulos sospechosos. Esqueleto torácico sin lesiones traumáticas ni destructivas evidentes.

Impresión:
Examen sin evidencias de tromboembolismo pulmonar. Algunas opacidades en vidrio esmerilado basales posteriores bilaterales que pueden ser de origen inflamatorio-infeccioso o bien corresponder a falta de expansión pulmonar.